Tomografía computada de tórax

Hallazgos:
Árbol traqueo bronquial principal permeable. No se observa imágenes de condensación ni nódulos pulmonares mayores de 4 mm. Opacidades lineales en la periferia de la base pulmonar derecha y en lóbulo medio, con algunas bronquioloectasias por tracción. Pericardio sin alteraciones. Corazón de tamaño normal. Ateromatosis coronaria. Grandes vasos mediastínicos de calibre y trayecto normales. Ateromatosis cálcica de la aorta y de troncos supraaórticos. No se observa linfonodos mediastínicos aumentados de tamaño. Acuñamiento anterior del cuerpo vertebral L1. Focos de enostosis en séptimo arco costal anterior izquierdo. Pequeño nódulo hipodenso tiroideo derecho. Pequeña hernia hiatal por deslizamiento.

Impresión:
Examen sin evidencias de metástasis de primario conocido. Fractura del cuerpo vertebral de L1. Pequeña hernia hiatal. Ateromatosis aórtica y coronaria. Mínimos cambios fibróticos pulmonares derechos.